TC de tórax
Hallazgos: Examen técnicamente adecuado, con buena opacificación de la arteria pulmonar y sus ramas. No se observan defectos de llene en el árbol arterial pulmonar compatibles con trombos. Tronco de la arteria pulmonar de 25 mm de diámetro. Cámaras cardiacas de tamaño conservado, con relación VD/VI < 1. Grandes vasos mediastínicos sin alteraciones. No se observan linfonodos mediastínicos aumentados de tamaño. Adenopatía hiliar izquierda de 12 mm, inespecífica. Superficies pleurales y pericardio sin alteraciones. Árbol traqueo-bronquial principal permeable. Pulmones sin imágenes de condensación ni nódulos mayores a 6 mm. Tenues opacidades nodulares centrolobulillares periféricas bilaterales, algo mayores en bases pulmonares. Escaso enfisema centrolobulillar y paraseptal, de predominio en lóbulos superiores. Esqueleto torácico sin lesiones traumáticas ni infiltrativas evidentes.
Impresión: Examen sin evidencias de tromboembolismo pulmonar. Tenues opacidades nodulares centrolobulillares periféricas, que pueden estar en contexto de una bronquiolitis respiratoria. Enfisema pulmonar. Adenopatía hiliar izquierda, inespecífica.